Descripción de hallazgos: La arteria pulmonar y sus ramas presentan adecuada opacificación tras la administración de medio de contraste. No se observa defectos de llenado endoluminales. El tronco de la arteria pulmonar mide 24 mm de diámetro. La relación ventrículo derecho - izquierdo es menor a 1. Corazón de tamaño normal en límite alto. Calcificaciones en las arterias coronarias y anillo valvular aórtico. No se observa derrame pericárdico. Opacidades reticulares intralobulillares asociadas a bronquiectasias y formación de microquistes de predominio periférico en forma difusa y bilateral, en el contexto de fibrosis pulmonar. Opacidades de relleno alveolar, algunas de carácter nodular en ambos campos pulmonares, de predominio en lóbulos superiores. Enfisema centrolobulillar en lóbulo superior izquierdo. No se observa derrame pleural. Aorta y grandes vasos permeables. Presenta múltiples placas de ateroma en su pared, algunas de ellas calcificadas. Linfonodos mediastínicos y axilares izquierdos aumentados de tamaño, miden hasta 14 mm de diámetro. Aumento de las partes blandas del hilio derecho.
Impresión: Examen negativo para TEP. Opacidades de relleno alveolar bilateral que pudieran estar en el contexto de cuadro infeccioso. Enfermedad pulmonar difusa con los caracteres de fibrosis pulmonar. Enfisema del lóbulo superior izquierdo. Ateromatosis cálcica aórtica y coronaria. Adenopatías mediastínicas y axilares izquierdos.